DESCRIPCIÓN DE HALLAZGOS:
Árbol tráqueo-bronquial principal permeable. Grandes vasos mediastínicos de trayecto y calibre normal. Tronco de arteria pulmonar mide 24 mm. Pulmones bien insuflados, sin imágenes de condensación. Nódulo de 3mm en segmento anterior del LSI, de naturaleza indeterminada. Nódulo de 2 mm en el segmento apical del LSD. No se observa derrame pleural. No se observa linfonodos mediastínicos aumentados de tamaño. Conglomerado de adenopatías cervicales anteriores derecha de 4 cm de diámetro. Corazón de tamaño normal. En cortes de abdomen se observa conglomerado adenopatias retroperitoneales, con un diámetro mayor de 10cm.

IMPRESIÓN DIAGNÓSTICA:
Pequeños nódulos pulmonares, de naturaleza indeterminada. Conglomerado de adenopatías cervicales y retroperitoneales.